TC DE TÓRAX
DESCRIPCIÓN DE HALLAZGOS: Árbol tráqueo-bronquial principal permeable. Pulmones bien insuflados, sin imágenes de condensación. Pequeños nódulos menores a 4 mm en el segmento lateral del lóbulo medio y en el segmento basal posterior del lóbulo inferior izquierdo. Quiste enfisematoso de 10 mm en el segmento posterior del lóbulo superior derecho. Grandes vasos mediastínicos de trayecto y calibre normal. Placas de ateroma calcificado en arco aórtico, vasos supraaórticos y arterias coronarias. No se observa derrame pleural ni derrame pericárdico. No se observa linfonodos mediastínicos aumentados de tamaño. Adenopatía calcificada paratraqueal derecha de 17 mm y otras de menor tamaño en el hilio derecho y subcarinal. Corazón de tamaño normal. Vía biliar extrahepática prominente mide hasta 8 mm sin un factor obstructivo evidente. Quistes simples renales bilaterales, el de mayor tamaño a izquierda mide 23 mm. Cambios degenerativos multisegmentarios de la columna dorsal. Pequeño nódulo tiroideo izquierdo de 12 mm.
IMPRESIÓN: Adenopatía mediastínica calcificada, sin significado patológico actual. Ateromatosis cálcica aorto-coronaria. Nódulo tiroideo izquierdo.